TC de tórax

Descripción de hallazgos:
Tráquea y bronquios principales permeables. Han aparecido algunos pequeños focos de relleno alveolar nodulares y densidades centrolobulillares en el segmento posterior del lóbulo superior derecho Mínimo derrame pleural bilateral. Corazón de tamaño normal. Pericardio sin alteraciones. No se observa representación de las venas yugular interna, braquiocefálica y parte de la vena subclavia a izquierda. Dilatación de la vena ácigos, sin cambios. Circulación colateral venosa en pared torácica y mediastino. Reservorio de quimioterapia pectoral derecho extremo distal en vena cava superior. Escasas burbujas de gas adyacentes al reservorio. Disminución de tamaño de las adenopatías cervicales inferiores izquierdas, de 14 a 11 mm. Esqueleto torácico sin lesiones destructivas evidentes.

Impresión:
Pequeños nódulos focales en el lóbulo superior derecho, pueden ser de origen inflamatorio. Derrame pleural laminar bilateral. Signos de trombosis venosa crónica yugular interna, braquiocefálica y subclavia izquierda. Disminución de tamaño de las adenopatías cervicales inferiores izquierdas.